TC de tórax
Descripción de hallazgos: Tráquea y bronquios permeables, de calibre conservado. Parénquima pulmonar de estructura normal. Los nódulos pulmonares visualizados en exámenes previos no presentan cambios de morfología ni tamaño, el mayor de ellos corresponde a un nódulo en vidrio esmerilado en el segmento posterior del lóbulo superior derecho que mide 7 mm. No se observan focos de condensación. Superficies pleurales normales, sin derrame. Corazón y grandes vasos sin cambios. Prótesis valvular mitral. Linfonodos hiliares de tamaño normal. Linfonodos mediastínicos levemente aumentados de tamaño, sin variaciones. Suturas metálicas esternales. No se identifican lesiones óseas destructivas.
Impresión: Nódulos pulmonares estables. Linfonodos mediastínicos levemente aumentados de tamaño, sin cambios.